TC DE TÓRAX

HALLAZGOS:
Artefacto por movimiento respiratorio en las bases pulmonares, que disminuye la calidad de imagen. Adecuado contraste de la arteria pulmonar y sus ramas. No se observa defectos de llene sugerentes de trombos. Tronco arterial pulmonar de calibre normal, mide 25 mm. Corazón con dilatación de la aurícula izquierda. Prótesis valvular mitral. Calcificaciones coronarias. No se observa derrame pericárdico. Aorta torácica de calibre normal, con placas de ateroma parcialmente calcificadas parietales. No se observa adenopatías. No se observa derrame pleural. Vía aérea principal permeable. Enfisema paraseptal sustancial y centrolobulillar leve. Opacidades reticulares y en banda subpleurales bibasales, con algunas bronquiolectasias por tracción. No se observa panalización. Pequeños focos de relleno alveolar periféricos en las bases pulmonares, mayor a derecha. No se identifica nódulos pulmonares de morfología sospechosa. Esqueleto torácico sin lesiones infiltrativas. Alambres de esternotomía continuos. Nódulos renales hipodensos de aspecto quístico.

IMPRESIÓN DIAGNÓSTICA:
Sin evidencias de tromboembolismo pulmonar. Signos de enfermedad pulmonar difusa, con algunos elementos de fibrosis, con patrón de probable UIP. Pequeños focos de relleno alveolar bibasales. Ateromatosis aórtica y coronaria. Enfisema pulmonar.